Descripción de hallazgos: Vía aérea principal permeable. Tubo traqueal con extremo distal en el bronquio fuente derecho. Atelectasia del lóbulo inferior izquierdo, en la periferia del segmento basal lateral se observa una imagen redonda con contenido aéreo de 7 mm, de pared fina, inespecífica. No se observa nódulos de morfología sospechosa. Retículo subpleural asociado a bronquiolectasias por tracción, de predominio basal, no se observa panalización como característica. No se identifica derrame pleural ni neumotórax. Grandes vasos mediastínicos permeables y de calibre conservado. Calcificaciones parietales aórticas. Corazón de tamaño normal, no se observa derrame pericárdico. No se identifica adenopatías según criterio de tamaño. Hernia hiatal por deslizamiento. Esófago distendido, con contenido líquido. Fracturas por aplastamiento de los cuerpos vertebrales T6 y T9, con colapso de estos, a nivel de T9 hay leve pérdida del alineamiento del muro posterior vertebral, con disminución del diámetro del canal raquídeo.
Impresión diagnóstica: Intubación monobronquial derecha. telectasia del lóbulo inferior izquierdo. Enfermedad pulmonar intersticial con algunos elementos de fibrosis, con patrón de probable neumonía intersticial usual. Hernia hiatal. Ateromatosis aórtica. Fracturas vertebrales dorsales.